TC de tórax

Descripción de hallazgos:
Examen técnicamente adecuado, con opacificación apropiada de la arteria pulmonar y sus ramas. No se observan defectos de llenado en la circulación arterial pulmonar compatibles con trombos. Tronco de la arteria pulmonar de calibre normal, mide 21 mm de diámetro. Leve dilatación de arterias bronquiales. Árbol traqueo-bronquial principal permeable. Cámaras cardiacas de tamaño conservado, con relación VD/VI < 1. No se observa derrame pericárdico. Restantes grandes vasos mediastínicos de calibre normal. Pulmones adecuadamente insuflados, sin focos de condensación Nódulos pulmonares bilaterales de hasta 5 mm (imágenes 61, 131, 146, 243 y 262 en pulmón izquierdo e imágenes 167, 190, 203 y 212 en pulmón derecho, de la serie 1) No se identifica derrame pleural. No se observan linfonodos mediastínicos aumentados de tamaño. Esqueleto torácico sin lesiones de aspecto agresivo.

Impresión:
Examen sin evidencias de tromboembolismo pulmonar. Pequeños nódulos pulmonares bilaterales de hasta 5 mm inespecíficos.